INFORME DE TC DE TÓRAX
HALLAZGOS: Árbol tráqueo-bronquial principal permeable. Aorta ascendente aumentada de tamaño con diámetro de 45 mm de diámetro. Aorta descendente elongada, de calibre normal. Arteria pulmonar permeable y de calibre normal. Pulmones bien insuflados, sin condensación ni nódulos. No se observa derrame pleural, ni pericardico. Linfonodos paratraqueales anteriores de hasta 12 mm en eje corto. Corazón de tamaño normal. Masa sólida de 8 cm. en el riñón izquierdo.
IMPRESIÓN: Masa renal izquierda sugerente de Ca de celulas renales. Dilatación de aorta ascendente. Adenopatías paratraqueales.